Tomografía computada de tórax

Hallazgos:
Extenso vidrio esmerilado de distribución difusa bilateral, algo más confluente hacia el aspecto perihiliar. Foco de relleno alveolar del segmento medial del lóbulo medio. Banda atelectásica subsegmentaria hacia el aspecto posterior del lóbulo inferior derecho y los segmentos basales izquierdo. Pequeño nódulo sólido de 4 mm ubicado en el segmento apicoposterior del lóbulo superior izquierdo, y otro de 3 mm en la lingula, ambos de aspecto indeterminado. Corazón de tamaño normal. No se observa derrame pericárdico. Grandes vasos mediastínicos son de trayecto y calibre normales. Linfonodos paratraqueales derechos, paraaórtico y subcarinales aumentados de tamaño hasta 11 mm en su eje menor. Nódulo tiroideo izquierdo hipodenso de 13 mm de diámetro mayor. Pequeña hernia hiatal por deslizamiento. No se observa derrame pleural. No se observa lesiones destructivas del esqueleto torácico.

Impresión:
Extenso vidrio esmerilado bilaterales que dado los antecedentes clínicos, considerar como primera posibilidad infección por germen oportunista particularmente pneumocystis jiroveci. Foco de condensación del lóbulo medio. Adenopatías mediastínicas. Nódulo tiroideo izquierdo Pequeña hernia hiatal.